Tomografía computada de tórax

Hallazgos:
Examen técnicamente adecuado, con buena opacificación de la arteria pulmonar y sus ramas. No se observan defectos de llene en el árbol arterial pulmonar compatibles con trombos. Tronco de la arteria pulmonar de 19 mm de diámetro. Cámaras cardiacas de tamaño conservado, con relación VD/VI < 1. Placas de ateroma complejas en el cayado aórtico y aorta descendente. Estenosis en el origen de la subclavia izquierda. No se observan linfonodos mediastínicos aumentados de tamaño. Derrame pleural bilateral leve, sin signos de tabicación. Pericardio sin alteraciones. Árbol traqueo-bronquial principal permeable. Tubo traqueal con extremo a 28 mm de la carina. Opacidades en vidrio esmerilado parchadas en lóbulo superior derecho pequeño foco de relleno alveolar en el segmento posterior. Enfisema paraseptal y centrolobulillar. Bandas atelectásicas subsegmentarias y atelectasias pasivas parciales de lóbulos inferiores. Esqueleto torácico sin lesiones traumáticas ni infiltrativas evidentes. Tubo drenaje pleural izquierdo con extremo región postero-basal de la cavidad pleural. Sonda enteral avanzada en abdomen. Tubo de drenaje ingresando por línea media anterior subxifoídea con extremo en relación a cambios postquirúrgicos esófago-enterales. Otro tubo a nivel donde se visualiza sólo extremo proximal. Stent en vía biliar. Leve neumoperitoneo. Ascitis leve.

Impresión diagnóstica:
Examen sin evidencias de tromboembolismo pulmonar. Derrame pleural bilateral leve y atelectasias pasivas parciales de lóbulos inferiores. Opacidades en vidrio esmerilado en lóbulo superior derecho que pueden tener origen inflamatorio-infeccioso. Enfisema pulmonar. Leve neumoperitoneo. Ascitis leve.